Hallazgos: Opacidades pulmonares difusas bilaterales, han aumentado particularmente en la base izquierda, donde se observa mayor condensación y densidad de las opacidades. En el resto del parénquima no se observan cambios significativos. No se observa derrame pleural. Grandes vasos mediastínicos de calibre normal. Corazón de tamaño normal. No se observan linfonodos mediastínicos mayores a 10 mm.
Impresión: Progresión de las opacidades pulmonares en el lóbulo inferior izquierdo.